Tomografía computada de tórax
Descripción de hallazgos: Examen técnicamente adecuado, con buena opacificación de la arteria pulmonar y sus ramas. Defecto de llene compatible con trombo, en la rama para el segmento lateral del lóbulo inferior izquierdo. Tronco de la arteria pulmonar de 23 mm de diámetro. Cámaras cardiacas de tamaño conservado, con relación VD/VI < 1. Grandes vasos mediastínicos sin alteraciones. No se observan linfonodos mediastínicos aumentados de tamaño. Superficies pleurales y pericardio sin alteraciones. Árbol traqueo-bronquial principal permeable. Pulmones adecuadamente insuflados, sin imágenes de condensación ni nódulos sospechosos. Esqueleto torácico sin lesiones. Catéter subclavio derecho con extremo distal en vena cava superior. Sonda cursando por esófago con extremo distal en estómago.
Impresión: Tromboembolismo pulmonar segmentario del lóbulo inferior izquierdo, sin signos de sobrecarga ventricular.